Hallazgos: Árbol traqueo-bronquial principal permeable. Pulmones adecuadamente insuflados. No se observan imágenes de condensación ni nódulos sospechosos mayores de 4 mm. Cicatriz lineal en el lóbulo superior izquierdo. No se observa opacidad focal en vidrio esmerilado en el segmento basal posterior del LII presente en examen previo. Superficies pleurales y pericardio sin alteraciones. Corazón de tamaño normal. Grandes vasos mediastínicos de trayecto y calibre normales. No se observan linfonodos mediastínicos aumentados de tamaño. Signos de espondilosis dorsal. No se observan en el esqueleto óseo torácico lesiones traumáticas ni infiltrativas evidentes.
Impresión diagnóstica: Examen sin evidencia de diseminación secundaria.